TOMOGRAFÍA COMPUTADA DE TÓRAX

HALLAZGOS:
Arbol traqueobronquial principal permeable. No se observan imágenes de condensación. No se observa derrame pleural ni neumotórax. Aorta ascendente mide 31 mm. Tronco de arteria pulmonar mide 27 mm. Linfonodos paratraqueal derecho de 5 mm. Corazón de tamaño normal. No se observa derrame pericárdico. No se observan evidentes lesiones óseas. Asimetría de la densidad mamaria, con mayor densidad en el cuadrante superoexterno izquierdo que debe corresponder a la lesión neoplásica conocida. Linofnodos axilares izquierdos levemente aumentados de tamaño.

IMPRESIÓN:
Examen sin hallazgos sugerentes de diseminación secundaria intratorácica.